Tomografía computada de tórax

Antecedentes: Obs. TEP. Antecedentes: Examen técnicamente adecuado, con buena opacificación de la arteria pulmonar y sus ramas. No se observa defectos de llene en el árbol arterial pulmonar compatible con trombos. Tronco de la arteria pulmonar es de calibre normal, mide 21 mm. Cámaras cardíacas de tamaño conservado, con relación VD/ VI menor a 1. Grandes vasos mediastínicos de trayecto y calibre normales. No se observa linfonodos mediastínicos aumentados de tamaño. Superficies pleurales y pericardio sin alteraciones. Árbol traqueo-bronquial principal permeable. Opacidad nodular en vidrio esmerilado de aproximadamente 16 mm, en segmento apicoposterior del lóbulo superior derecho (imagen 80). Leve enfisema paraseptal de predominio en lóbulos superiores. Esqueleto torácico sin lesiones traumáticas ni destructivas.

Impresión diagnóstica:
Examen sin evidencia de tromboembolismo pulmonar. Nódulo sub sólido pulmonar izquierdo. Se sugiere controlar en tres meses. Leve enfisema pulmonar.